Informe de TC de tórax

Descripción de hallazgos:
Árbol traqueo-bronquial principal permeable. Ha aparecido un foco de condensación que compromete gran parte del lóbulo inferior izquierdo y pequeñas áreas de relleno alveolar en la base pulmonar derecha. Nódulos pulmonares sólidos distribuidos de forma aleatoria bilaterales, los de mayor tamaño en el segmento apical del lóbulo superior derecho mide 6 mm (Imagen 58) y en la língula de 7 mm (Imagen 141), sin cambios significativos. Superficies pleurales y pericardio sin alteraciones. Corazón de tamaño normal. Calcificación del anillo mitral. Grandes vasos mediastínicos de trayecto y calibre normales. Ateromatosis cálcica de la aorta, troncos supraaórticos y arterias coronarias. No se observa adenopatías mediastínicas ni axilares. Dos sondas enterales con extremos distales en abdomen. No hay evidencia de lesiones óseas traumáticas ni destructivas en el esqueleto visualizado. Osificación del ligamento longitudinal anterior, que podría estar en contexto de DISH.

Impresión:
Condensación del lóbulo inferior izquierdo y focos de relleno alveolar basales derechos, no evidenciados en estudio previo, considerar origen aspirativo. Nódulos pulmonares bilaterales, sin variación de tamaño. Ateromatosis aorto-coronaria.